HALLAZGOS:
Barras de fijación y tornillos transpediculares en la columna tóraco-lumbar, que generan artefacto metálico que dificulta la evaluación de este estudio. Adecuada opacificación de la arteria pulmonar y sus ramas. No se observa defectos de llene compatibles con trombos. El tronco de la arteria pulmonar mide 28 mm. Cámaras cardíacas de calibre conservado, con relación VD/ VI menor de 1. Leve derrame pericárdico. Grandes vasos mediastínicos de calibre y trayecto normales. No se observa linfonodos mediastínicos aumentados de tamaño. Leve derrame pleural bilateral. Árbol traqueo-bronquial principal permeable. Engrosamiento septal liso en el lóbulo superior derecho. No se observa focos de condensación. Ascenso del hemidiafragma derecho. Atelectasias subsegmentarias en los lóbulos inferiores. No se observa lesiones óseas destructivas. Leve enfisema de partes blandas en la región dorsolumbar.

IMPRESIÓN:
Sin evidencias de tromboembolismo pulmonar. Signos de edema pulmonar del LSD. Leve derrame pleural bilateral.